TC DE TÓRAX
DESCRIPCIÓN DE HALLAZGOS: Árbol traqueo-bronquial principal permeable. Resolución casi completa de compromiso pulmonar, persistiendo tenues focos de vidrio esmerilado periféricos en lóbulos inferiores y en segmentos posteriores de lóbulos superiores. No se observa focos de condensación ni nódulos sospechosos. No ha aparecido derrame pleural ni neumotórax. Corazón de tamaño normal. Grandes vasos mediastínicos de trayecto y calibre normales. Catéter venoso central de inserción periférica subclavio izquierdo con extremo distal insinuado en vena cava superior. No se observa adenopatías según criterio de tamaño. Ginecomastia bilateral. Esqueleto torácico sin lesiones de aspecto agresivo.
IMPRESIÓN: Disminución significativa del compromiso pulmonar respecto a estudio previo.